TOMOGRAFÍA COMPUTADA DE TÓRAX

HALLAZGOS:
Árbol traqueo-bronquial permeable. Pulmones adecuadamente insuflados, no se observan condensaciones ni nódulos sospechosos. Engrosamiento pleural apical bilateral de aspecto cicatricial. Pericardio sin alteraciones. Corazón de tamaño normal. Vasos mediastínicos de trayecto y calibre normales. No se observan linfonodos mediastínicos aumentados de tamaño. Esqueleto torácico sin lesiones traumáticas ni infiltrativas evidentes.

IMPRESIÓN:
Examen sin evidencias actuales de diseminación intratorácica.